TC DE TÓRAX
DESCRIPCIÓN DE HALLAZGOS: Examen técnicamente adecuado, con buena opacificación de la arteria pulmonar y sus ramas. Trombosis y dilatación del tronco principal de la arteria pulmonar, que se extiende a las ramas principales derecha e izquierda y la totalidad de las arterias lobares y segmentarias. Se asocia a dilatación del tronco de la arteria pulmonar hasta 32 mm, marcada dilatación de las cavidades cardiacas derechas, abombamiento hacia la izquierda del septo interauricular y desviación a izquierda del septum interventricular. No se observa derrame pericárdico. Trombo de aproximadamente 34 x 13 mm en el lumen del tercio apical del VD. Dilatación de arterias bronquiales derecha e izquierda con diámetro máximo de 3 mm. Aorta torácica permeable, placas de ateroma parcialmente calcificadas, destacando una placa hipodensa de bordes irregulares en la aorta descendente. El resto de la aorta descendente presenta calcificaciones parietales difusas. Extenso relleno alveolar periférico que compromete casi todo el lóbulo inferior izquierdo, rodeado de vidrio esmerilado. Otros focos de vidrio esmerilado también periféricos, de morfología cuneiforme y base pleural en los lóbulos superiores, el mayor a derecha. Atenuación en mosaico bilateral difuso, con acentuada disminución de calibre de los vasos pulmonares de las áreas hipodensas. Árbol traqueo-bronquial principal permeable. No se identifica adenopatías mediastínicas ni hiliares. Leve derrame pleural bilateral, mayor a izquierda. Cambios degenerativos de la columna dorsal asociados a acuñamiento de T11, sugerente de fractura por insuficiencia. Retrolistesis de T12 sobre L1.
IMPRESIÓN DIAGNÓSTICA: Extenso tromboembolismo pulmonar agudo de alto riesgo, asociado a signos de hipertensión pulmonar, sobrecarga de cavidades derechas y trombo intraventricular derecho. Focos de infarto - hemorragia pulmonares múltiples, con mayor compromiso del lóbulo inferior izquierdo. Ateromatosis aórtica con placa de aspecto vulnerable en aorta descendente. Leve derrame pleural bilateral, mayor a izquierda. Acuñamiento de T11 sugerente de fractura por insuficiencia antigua.